TOMOGRAFÍA COMPUTADA DE TÓRAX
HALLAZGOS: Tráquea y bronquios principales permeables y de calibre normal. En el segmento posterior del lóbulo inferior derecho se observa una opacidad nodular de 5 mm de diámetro. En el segmento lateral del lóbulo inferior izquierdo se visualiza un nódulo de 4 mm de diámetro mayor, ambos no calcificados. Otro nódulo se observa en segmento basal anterior del lóbulo inferior derecho de 2 mm. No se observan otros nódulos, focos de condensación ni signos de enfermedad intersticial. En el mediastino los grandes vasos presentan configuración y calibre conservado. Corazón de tamaño normal. Linfonodos mediastínicos de tamaño normal.
IMPRESIÓN DIAGNÓSTICA: Pequeños nódulos pulmonares de aspecto tomográfico indeterminado.